Informe de TC de tórax

Descripción de hallazgos:
Árbol traqueo-bronquial principal permeable. No se observa imágenes de condensación. Nódulos pulmonares de hasta 4 mm en los lóbulos superiores, sin variaciones significativas de tamaño. Dos nódulos subpleurales de 3 mm en el lóbulo inferior derecho, sin cambios. Resto de nódulos sin variaciones de tamaño. Han desaparecido las opacidades en vidrio esmerilado vistas en estudio previo. Superficies pleurales y pericardio sin alteraciones. Corazón de tamaño normal. No se observa adenopatías hiliares . Leve aumento de tamaño de linfonodo paraesofágico inferior de 5 a 9 mm. Lesiones osteolíticas y escleróticas en los arcos costales bilaterales, sin cambios significativos. Pequeña hernia hiatal por deslizamiento.

Impresión diagnóstica:
Nódulos pulmonares bilaterales, de carácter indeterminado, estables. Leve aumento de tamaño de un linfonodo paraesofágico inferior. Lesiones mixtas en arcos costales, sin cambios. Hernia hiatal.